TOMOGRAFÍA COMPUTADA DE TÓRAX
HALLAZGOS: Árbol traqueo-bronquial principal permeable. Ha disminuido significativamente las áreas de vidrio esmerilado difuso y prácticamente se han resuelto los micronódulos centrolobulillares descritos previamente, persistiendo estos hallazgos en menor medida aún en los lóbulos inferiores. No se evidencia áreas de atrapamiento aéreo categórico en examen espirativo. No han aparecido focos de condensación ni nódulos sospechosos. Persisten imágenes quísticas aéreas aisladas a derecha, sin cambios. Superficie pleural y pericardio sin alteraciones. Corazón de tamaño conservado. Grandes vasos mediastínicos de trayecto y calibre normal. Linfonodos mediastínicos de tamaño conservado. Sin evidencia de lesiones óseas traumáticas ni destructivas. Aerobilia.
IMPRESIÓN DIAGNÓSTICA: Disminución significativa del compromiso pulmonar difuso descrito.